Tomografía computada de tórax

Descripción de hallazgos:
Signos de neumonectomía del lóbulo superior derecho con clips quirúrgicos mediastinales. Árbol tráqueo-bronquial principal permeable. Atelectasia del segmento medial del lóbulo medio Pulmones bien insuflados. Densidades en vidrio esmerilado parcheadas bilaterales, más evidente en el segmento anterior del LSI. Leve enfisema centroacinar y paraseptal. No se observa derrame pleural. No se observa linfonodos mediastínicos aumentados de tamaño. Corazón de tamaño normal. Grandes vasos mediastínicos de trayecto y calibre normal. Placas de ateroma aórticas y de vasos supraaórticos, algunas calcificadas. Algunas placas son protruyentes al lúmen y sugieren presentar trombos adheridos. Nódulos tiroideos, el mayor mide 15 mm.

Impresión:
Cambios quirúrgicos derechos. Atelectasia parcial del lóbulo medio. Densidades parenquimatosas en vidrio esmerilado parcheadas, que pueden corresponder a focos inflamatorios. Enfisema leve. Ateromatosis aórtica y de troncos arteriales supraaórticos. Nódulos tiroideos.